HALLAZGOS: Examen técnicamente adecuado, con buena opacificación de la arteria pulmonar y sus ramas. No se observan defectos de llene en el árbol arterial pulmonar compatibles con trombos. Tronco de la arteria pulmonar de 32 mm de diámetro. Cámaras cardiacas de tamaño aumenta, con relación VD/VI < 1. Grandes vasos mediastínicos sin alteraciones. Placas de ateromas calcificadas en arco y segmento descendente de la aorta, origen de vasos supraaórticos y arterias coronarias.. Se observan algunos linfonodos mediastínicos aumentados de tamaño, de hasta 15 mm, las de mayor tamaño paratraqueal derecha y otra supraclavicular izquierda, ambas con centro hipodenso. Superficies pleurales y pericardio sin alteraciones. Árbol traqueo-bronquial principal permeable. Pulmones poco insuflados, con tenues imágenes de opacidad en vidrio esmerilado en posición declive. No se observan nódulos mayores de 3 mm. Bandas atelectásicas subsegmentarias basales derechas. Leve derrame pleural bilateral mayor a izquierda. Esqueleto torácico sin lesiones traumáticas ni infiltrativas evidentes. Suturas metálicas esternales continuas y clips quirúrgicos de revascularización miocárdica. Electrodos epicárdicos continuos y dispositivo marcapasos sobreproyectado en hemitórax izquierdo, con cables continuos y electrodos con extremo distal en aurícula y ventrículo derechos. Liquido libre perihepático y periesplénico.
IMPRESIÓN DIAGNÓSTICA: Examen sin evidencias de tromboembolismo pulmonar. Cardiomegalia. y signos de hipertensión pulmonar. Signos de congestión pulmonar, asociado a leve derrame pleural bilateral. Linfoadenopatías mediastínicas según lo descrito. Enfermedad ateromatosa de aorta, vasos supra-aórticos y coronarios. Liquido libre intra-abdominal.